TC de tórax

Hallazgos:
Tráquea y bronquios permeables. Bocio difuso con múltiples nódulos hipodensas de hasta 20 mm, de predominio del lóbulo tiroideo izquierdo el cual presenta extensión intratorácica hacia el mediastino superior, determinando desplazamiento traqueal a derecha y leve compresión. No se identifican nódulos pulmonares sospechosos ni focos de condensación. Pequeña opacidad nodular de 2 mm pericisural en lóbulo medio (imagen 165), con el aspecto de un linfonodo intrapulmonar. Superficies pleurales y pericardio sin alteraciones. Grandes vasos mediastínicos de calibre normal. En este estudio no dirigido se observa un defecto de llene de una rama de la arteria pulmonar para segmento basal posterior del lóbulo inferior derecho, que pudiera ser por artefacto de flujo. Pequeñas placas ateromatosas parcialmente calcificadas en el cayado aórtico. Corazón de tamaño normal. Arteria pulmonar de calibre normal. No se identifican adenopatías mediastínicas ni axilares. Lesión sólida mamaria derecha de 3,1 cm, acorde con antecedentes de referencia. Esqueleto torácico sin lesiones óseas destructivas ni infiltrativas evidentes.

Impresión:
Examen sin evidencias de compromiso metastásico a distancia en el tórax. Masa mamaria derecha de aspecto neoplásico, acorde con a antecedentes clínicos. Bocio multinodular con extensión intratorácica, que determina leve compresión y desplazamiento traqueal. Ateromatosis aórtica. Defecto de llene en una rama segmentaria del lóbulo inferior derecho, que puede ser por artefacto de flujo, parece menos posible tromboembolismo. Por seguridad y dado antecedentes se sugiere controlar.